Informe de TC de tórax
Antecedentes clínicos: Cirugía 2 semanas (colectomia izquierda lpc + anastomosis primaria). Actualmente dolor abdominal HD- periumbilical. Se solicita descartar tep en relación a factores de riesgo.
Hallazgos: Se logra adecuada opacificación de la arteria pulmonar y de sus ramas principales, no identificando defectos de llene compatibles con trombos. Corazón de tamaño normal, con adecuada relación de las cámaras ventriculares. Extensas calcificaciones en vasos coronarios . Tronco de la arteria pulmonar de calibre normal, mide 27 mm. Aorta torácica de calibre conservado en todos sus segmentos. Escasas placas ateromatosas mixtas en el arco y aorta descendente. Troncos supraaórticos de configuración habitual y con placas ateromatosas mixtas, la mayor e ellas en subclavia izquierda y de superficie algo irregular. Vía aérea central principal permeable. No identifico focos de condensación ni nódulos pulmonares sospechosos mayores de 5 mm. Nódulo poligonal derecho de 5 mm adosado a la cisura menor con aspecto linfonodo intrapulmonar. Pericardio fino, sin derrame. No se observa derrame pleural. Linfonodos mediastínicos menores de 10 mm. Esqueleto torácico sin lesiones agresivas evidentes. Granuloma calcificado hacia el domo hepático.
Impresión diagnóstica: Estudio sin signos de tromboembolismo pulmonar agudo. Ateromatosis aortocoronaria y de vasos supraaórticos.